Informe de TC de tórax
Hallazgos: Vía aérea principal permeable. No se identifican focos de condensación. No se observan nódulos pulmonares mayores de 3 mm. No se observa derrame pleural. Grandes vasos mediastínicos de trayecto y calibre normales. Corazón de tamaño conservado. No se observan linfonodos mediastínicos ni hiliares aumentados de tamaño. Esqueleto sin lesiones significativas.
Impresión: Examen sin hallazgos patológicos.